Informe de TC de tórax
Hallazgos: Árbol tráqueo-bronquial principal permeable. Grandes vasos mediastínicos de trayecto y calibre normal. Pulmones bien insuflados, sin sombras de condensación. Pequeños nodulos adosados a la pleura en el pulmon derecho. Discreto aumento de grosor de las paredes bronquiales en segmentos basales del lobulo inferior derecho, con impactación mucosa de algunos bronquios subsegmentarios y densidades centrolobulillares en vidrio esmerilado. No se observa bronquiectasias centrales. No se observa derrame pleural. No se observa linfonodos mediastínicos aumentados de tamaño. Corazón de tamaño normal.
Impresión diagnóstica: Los hallazgos descritos son inespecíficos y posiblemente traducen un cuadro inflamatorio/infeccioso en el lobulo inferior derecho. No hay elementos imagenológicos que apoyen la sospecha de Aspergillosis broncopulmonar alérgica. Pequeños nodulos pulmonares adosados a la superficie pleural, de aspecto benigno.